TC de tórax
Descripción de hallazgos: En el hemitórax derecho se observa un tubo de drenaje pleural hacía anterior y otro basal en el tercio medio. Ha aumentado significativamente el derrame pleural derecho con densidad de hasta 55 UH, compatible con contenido hemático. También ha aumentado levemente el derrame pleural hacía anterior. Neumotórax en el espesor del derrame. Atelectasia pulmonar derecha secundaria. El derrame pleural izquierdo es de leve mayor cuantía que en estudio anterior. En el mediastino el corazón y grandes vasos no presentan cambios. Persiste un derrame pericárdico leve, de menor cuantía que en el estudio anterior. Neumomediastino adyacente a la pared esofágica que puede ser post-quirúrgico. Los tubos de drenaje del mediastino no han variado. No se observan colecciones en el mediastino. Tubo traqueal bien situado. La pared de la tráquea se observan bien delimitada sin imágenes de discontinuidad.. En la pared torácica se observa aumento de densidad hacía anterior sin cambios y una pequeña burbuja aérea. Fractura costal derecha.
Impresión: Aumento del derrame pleural derecho compatible con un hemotórax de moderada cuantía. Leve neumotórax derecho en el espesor del derrame. Derrame pleural izquierdo de leve mayor cuantía. Neumomediastino que puede ser post-quirúrgico.